TOMOGRAFÍA COMPUTADA DE TÓRAX

HALLAZGOS:
Tráquea y bronquios principales permeables. Parénquima pulmonar sin focos de condensación. Nódulo sólido de 13 mm en la língula (imagen 151), con calcificación central, sin cambios respecto a estudio previo. No se observa nuevos nódulos. Pleura y pericardio sin alteraciones. Corazón de tamaño normal. Grandes vasos mediastínicos de calibre y trayecto normales. Escasas placas de ateroma parietales en aorta descendente. No se observa linfonodos mediastínicos ni hiliares mayores a 10 mm. Esqueleto sin lesiones óseas destructivas. Pequeña hernia de Bochdalek izquierda con contenido adiposo.

IMPRESIÓN:
Nódulo pulmonar en la língula de aspecto benigno, estable respecto a estudio anterior.